Informe de TC de tórax
ANTECEDENTES CLÍNICOS: Ca gástrico. Estudio de etapificación. HALLAZOS: Tráquea y bronquios principales permeables. Atelectasias subsegmentarias en lóbulos inferiores. No se observa nódulos pulmonares sospechosos. Leve derrame pleural bilateral. Corazón de tamaño normal. Pericardio sin alteraciones. Grandes vasos mediastínicos de trayecto y calibre normal. No se observa linfonodos mediastínicos mayores de 10 mm. Lesiones osteolíticas en cuerpo de vértebra T2, en el sexto arco costal anterior izquierdo y en la lámina derecha del cuerpo vertebral T4. Moderada cantidad de líquido libre peritoneal perihepático y periesplénico.
Impresión diagnóstica: Leve derrame pleural bilateral. Lesiones osteolíticas vertebrales y costal izquierda, que pueden corresponder a implantes secundarios. Ascitis.